HALLAZGOS: Árbol traqueo-bronquial principal permeable. No se observa focos de condensación. Nodulos pulmonares de 4 mm en LSI y de 3 mm en segmento lateral del LM (Img 42,88) Atelectasia subsegmentaria de segmento inferior de la língula. Cisura pleural accesoria para el segmento basal medial del LII. No se observa derrame pleural Pericardio sin alteraciones. Corazón de tamaño normal. Grandes vasos mediastínicos de calibre y trayecto conservados. No se observan linfonodos mediastínicos aumentados de tamaño. Esqueleto torácico sin lesiones de aspecto agresivo. Gran hernia hiatal con ascenso de fondo y parte de cuerpo gástrico. Hernia diafragmática postero-lateral derecha con contenido adiposo.
IMPRESIÓN: Nódulos pulmonares de naturaleza indeterminada. Gran hernia hiatal.